Hallazgos:
Los pequeños nódulos pulmonares no presentan cambios al comparar con estudio previo. El mayor de ellos se ubica en el lóbulo inferior izquierdo y mide 5 mm. No han aparecido otros nódulos. Engrosamiento nodular de la pleura en el lóbulo inferior derecho de 20 mm de diámetro, también sin variaciones. Adyacente a este se aprecia otro engrosamiento nodular también sin cambios. Grandes vasos de configuración y calibre normal. Corazón de tamaño conservado. No se observan linfonodos hiliares o mediastínicos aumentados de tamaño. Adenopatías retrocrurales también sin variaciones.

Impresión diagnóstica:
Examen sin cambios al comparar con estudio anterior.